Informe de TC de tórax

Hallazgos:
Numerosos nódulos pulmonares sólidos bilaterales, de distribución al azar, algunos cavitados y que en su mayoría muestran incremento milimétrico de su tamaño. P.ej. el nódulo del segmento superior del lóbulo inferior derecho que antes era de 5 mm, actualmente mide 6 mm (imagen 115), y otro nódulo sólido en el segmento basal posterior del lóbulo inferior izquierdo que antes eran puntiforme, actualmente mide 4 mm. (Imagen 160). El nódulo de mayor tamaño y cavitado, mide 7 mm en su eje axial mayor (antes de 6 mm) y se ubica en el segmento basal posterior del lóbulo inferior izquierdo (imagen 189). No han aparecido nuevos nódulos mayores de 2 mm. Cambios postquirúrgicos en el lóbulo inferior derecho. Vía aérea principal permeable. Bronquio traqueal para el segmento apical del lóbulo superior derecho, como variante anatómica. Linfonodos mediastínicos menores de 10 mm. Corazón de tamaño normal. No se observa derrame pleural ni pericárdico. Catéter de quimioterapia con extremo distal en vena cava superior.

Impresión:
Nódulos pulmonares bilaterales compatibles con metástasis, la mayoría con discreto incremento de su tamaño y estables en número. Cambios post quirúrgicos en el lóbulo inferior derecho. Resto del estudio sin cambios.